TC DE TÓRAX
HALLAZGOS: En el espesor del lóbulo inferior derecho, comprometiendo los segmentos anterior y lateral se observa una masa de aspecto neoplásico que mide 4.1 x 3.8 cm. en el eje axial, de contornos lobulados y espiculados que contacta con la superficie pleural diafragmática. Engrosamiento bronquial y peribronquial bilateral en ambos lóbulos superiores con algunos bronquios levemente dilatados. Nódulo de 5 mm en el segmento apicoposterior del LSI. Leve patrón reticular periférico bilateral. Leve derrame pleural derecho. Grandes vasos de trayecto y calibre normal. Placas de ateroma calcificadas en la pared aórtica y de coronarias. Disminución de calibre de arteria subclavia izquierda por una placa de ateroma en su origen. Corazón de tamaño normal. No se observan linfonodos mediastínicos mayores de 10 mm, sin embargo un linfonodo paratraqueal superior es de mayor tamaño que lo habitual. Engrosamiento nodular de la glándula suprarrenal izquierda de 14 mm. de diámetro. Lesiones líticas de columna dorsal y costales compatibles con implantes secundarios, especialmente destacado en C3 que compromete el cuerpo vertebral y elementos posteriores.
IMPRESIÓN: Masa pulmonar derecha de aspecto neoplásico. Leve derrame pleural derecho. Metástasis óseas múltiples. Engrosamiento nodular de la glándula suprarrenal izquierda. Signos inflamatorios bronquiales y peribronquiales en los lóbulos superiores. Aterosclerosis aórtica y de arterias coronarias.